Hallazgos: Árbol traqueo-bronquial principal permeable. El neumotórax izquierdo ha aumentado en relación al examen previo, destacando leve desplazamiento mediastinico y de la tráquea hacia contralateral. Lo anterior se asocia a atelectasia y condensación del pulmón izquierdo. El parénquima pulmonar presenta múltiples imágenes quísticas y bronquiectasias en su mayoría cilíndricas y otras varicosas. No se aprecia derrame pleural. Se mantiene el patrón micronodular al azar del parénquima pulmonar derecho, con imágenes quísticas periféricas de predominio en lóbulos superiores. Pequeña banda atelectásica basal en el lóbulo inferior derecho. No se observan nódulos sólidos mayores a 3 mm Grandes vasos mediastínicos sin alteraciones en este estudio sin medio de contraste. Adenopatías paratraqueales izquierdas de hasta 15mm y retrocrurales de hasta 14mm. Corazón de tamaño normal. Esqueleto óseo sin lesiones. El esófago presenta una sonda enteral con extremo pasado el ángulo de Treitz, visible en el scout view. Esqueleto torácico sin lesiones.
Impresión: Neumotórax de severa cuantía en el pulmón izquierdo que impresiona de mayor cuantía en relación al examen previo. Patrón micronodular miliar pulmonar compatible con TBC similar al examen previo.